Tomografía computada de tórax

Hallazgos:
Granulomas calcificados en el pulmón derecho. Nódulo paracisural izquierdo de 3 mm sin cambios. No se observan otros nódulos ni focos de condensación. Superficies pleurales normales. Grandes vasos de configuración y calibre normal. La aorta ascendente mide 32 mm y la aorta descendente 21 mm. El tronco de la arteria pulmonar principal mide 24 mm. Corazón de tamaño normal. Linfonodos mediastínicos sin alteración.

Impresión:
Granulomas pulmonares derechos benignos. Pequeño nódulo paracisural izquierdo sin cambios.